TC de tórax
Antecedentes clínicos: Control cáncer de colon derecho operado en 2016. No se cuenta con tomografías de tórax previas.
Hallazgos: Vía aérea principal permeable. No se observa focos de condensación ni nódulos pulmonares sospechosos. No se observa derrame pleural. Superficie pleural lisa. Grandes vasos mediastínicos permeables y de calibre normal. Corazón de tamaño normal, no se observa derrame pericárdico. No se observa adenopatías mediastínicas. Nódulos tiroideos hipodensos, el mayor a derecha de 14 mm. Esqueleto torácico sin lesiones infiltrativas. Muy pequeña hernia hiatal por deslizamiento.
Impresión: Sin evidencias de diseminación secundaria. Nódulos tiroideos.